Tomografía computada de tórax

Hallazgos:
Árbol traqueo-bronquial principal permeable. Pulmones adecuadamente insuflados, sin focos de condensación ni nódulos pulmonares mayores de 4mm. Extensas adherencias pleurales en relación a seno costofrénico derecho, no se observa derrame pleural actual. Pericardio fino y sin derrame. Corazón de tamaño normal. Grandes vasos mediastínicos de trayecto y calibre normales. No se observan linfonodos mediastínicos mayores de 10 mm de diámetro menor. No se observan lesiones traumáticas ni destructivas evidentes.

Impresión diagnóstica:
Examen sin evidencia de diseminación torácica.